INFORME DE TC DE TÓRAX

HALLAZGOS:
Persiste la opacidad focal peribroncovascular del segmento apical del lóbulo superior derecho sin cambios (mide aproximadamente 8 mm). El nódulo en vidrio esmerilado de este segmento no ha aumentado de tamaño (mide 5 mm). El nodulo paracisural de 3 mm del segmento superior del lobulo inferior izquierdo no presenta cambios. Árbol tráqueo-bronquial principal permeable. Grandes vasos mediastínicos de trayecto y calibre normal. Pulmones bien insuflados, sin sombras de condensación. Calcificaciones aórticas. No se observa derrame pleural. No se observa linfonodos mediastínicos aumentados de tamaño. Linfonodos subcarinales calcificados. Corazón de tamaño normal.

IMPRESIÓN DIAGNÓSTICA:
Nódulos pulmonares de naturaleza indeterminada, estables en tamaño.